Tomografía computada de tórax
Hallazgos: Vía aérea central principal permeable. Leve engrosamiento bronquial difuso hacia lóbulos inferiores. No se aprecian focos de condensación ni nódulos sospechosos. Bandas atelectásicas subsegmentarias en lóbulo medio y lóbulos inferiores. Bandas subpleurales e incipiente retículo hacia el aspecto posterior de los lóbulos inferiores, inespecíficas. Corazón de tamaño normal. Pericardio fino, sin derrame. Calcificaciones en vasos coronarios. Aorta torácica descendente dilatada, mide hasta 34 mm en tercio proximal y a nivel de la unión toracoabdominal mide 31 mm. Algunas calcificaciones parietales en región sinusal, arco, aorta descendente y en troncos supraaórticos. Tronco de la arteria pulmonar de calibre normal. Calcificaciones pleuroparenquimatosas apicales y hacia el aspecto posterior del lóbulo superior derecho, de aspecto cicatricial. Linfonodos mediastínicos menores de 10 mm. Esqueleto torácico sin lesiones agresivas evidentes. Signos de daño hepático crónico.
Impresión: Estudio sin evidencia de neumonía multifocal. Atelectasias bibasales. Ateromatosis aortocoronaria y dilatación de la aorta descendente.